TC de tórax

Hallazgos:
Tráquea y bronquios principales permeables. Grandes vasos mediastínicos de trayecto y calibre normal. Remanente tímico en mediastino anterior. Ha aumentado con respecto a examen previo No se observa linfonodos mediastínicos aumentados de tamaño. Corazón de tamaño normal. Diminución del derrame pericárdico focal anterior. Pequeño nódulo adosado a la pleura en el segmento superior del inferior izquierdo de 7 mm, con aspecto de linfonodo intrapulmonar (imagen 123). Marcada diminución de alteración difusa del parénquima hepático compatible con esteatosis.

Impresión diagnóstica:
Aumento del tejido tímico ¿ hiperplasia tímica?. Remisión parcial del derrame pericárdico anterior. Esteatosis hepática . Pequeño nódulo pulmonar con características morfológicas de linfonodo intrapulmonar.